TC de tórax
Descripción de hallazgos: Traquea y bronquios principales permeables. No se identifica condensación ni nódulo pulmonar. Atelectasia de aspecto cicatricial en el segmento basal anteromedial izquierdo, asociado a engrosamiento pleural parietal residual. Leve derrame pleural derecho. Corazón de tamaño normal. Leve derrame pericardico. Se observa disminución de calibre del tronco venoso braquiocefálico izquierdo y de la subclavia derecha con circulación colateral. Resto de grandes vasos mediastínicos de calibre normal. El tronco de la arteria pulmonar mide 29 mm. Ha aumentado de tamaño la masa mediastínica paratraqueal derecha descrita en el examen anterior, la que en la actualidad mide 5.3 x 4.5 cm de diámetro mayor y se mantiene de bordes bien delimitados y densidad homogénea. Se identifican múltiples nódulos cervicales inferiores y supraclaviculares izquierdos aumentados de tamaño, que miden hasta 19 mm y se relacionan con la glándula tiroides, la cual se observa aumentada de tamaño, mayor que en estudio previo y con nódulos en su espesor. Signos de osteodistrofia renal.
Impresión: Sin hallazgos sugerentes de neumonia. Masa mediastínica de mayor tamaño respecto del examen previo. Considerar dentro de los diagnósticos diferenciales un quiste de duplicación del intestino anterior o una lesión tiroidea. Bocio multinodular de mayor tamaño que en estudio anterior. Leve derrame pleural derecho. Leve derrame pericárdico. Signos de trombosis venosa crónica de vena subclavia derecha y tronco braquiocefálico izquierdo.